TC de tórax

Hallazgos:
Se obtiene contraste adecuado de la arteria pulmonar y sus ramas. Tronco de la arteria pulmonar de calibre normal. Defectos de llene parcialmente oclusivos en al menos tres ramas subsegmentarias de lóbulo superior derecho y en el segmentos basal posterior del lóbulo inferior derecho. Cámaras cardiacas de tamaño dentro de rangos normales. Relación ventrículo derecho - ventrículo izquierdo menor a 1. Acumula secreciones en el bronquio fuente derecho. Nódulos pulmonares calcificados de aspecto benigno. Abundantes artefactos de movimiento en ambos pulmones lo que impide evaluar en forma adecuada el parénquima pulmonar. No se observa derrame pleural. Aerobilia. Disminución de volumen del lóbulo hepático izquierdo. Probable Colelitiasis.

Impresión:
Trombo embolismo pulmonar subsegmentario sin evidencias de sobrecarga del ventrículo derecho.